Informe de TC de tórax

Hallazgos:
Nódulo de 3 mm de diámetro en el segmento apical del lóbulo superior derecho. Nódulo de 3 mm de diámetro en el segmento superior del lóbulo inferior izquierdo. Nódulo con atenuación en vidrio esmerilado de 7 mm en el segmento lingular inferior. Nodulo con atenuación en vidrio esmerilado de 5 mm en el segmento lateral del lobulo medio. No se observa signos de fibrosis pulmonar. No se observa foco de condensación. El árbol traqueobronquial principal se observa permeable. Traqueocele de la pared posterior lateral derecha superior. Calcificaciones parietales aórticas. Cámaras cardiacas de tamaño normal. Calcificaciones en arterias coronarias. Calcificación del anillo de la válvula mitral. Electrodo marcapaso en aurícula derecha y ventrículo derecho. Hernia diafragmática posterior izquierda con contenido adiposo. Glandulas SSRR discretamente engrosadas. Nodulo con densidad grasa de 9 mm en la glandula SSRR derecha, compatible con mielolipoma